Informe de TC de tórax
Hallazgos: Árbol tráqueo-bronquial principal permeable. Grandes vasos mediastínicos de trayecto y calibre normal. Pequeña calcificación en arco aórtico y ductus arterioso. Pulmones bien insuflados, sin imágenes de condensación ni nódulos ni fibrosis. Pequeño quiste de 7 mm de paredes finas en segmento basal lateral del lóbulo inferior derecho. No se observa derrame pleural. Algunos linfonodos mediastinitos de hasta 6 mm. Corazón de tamaño normal.
Impresión: Examen sin hallazgos de fibrosis pulmonar. Pequeño quiste enfisematoso aislado en lóbulo inferior derecho.